Informe de TC de tórax
Hallazgos: Vía aérea principal permeable. No se observa focos de condensación, áreas de vidrio esmerilado ni nódulos pulmonares de carácter sospechoso. Cisura accesoria de la língula, como variante anatómica. No se observa derrame pleural. Grandes vasos mediastínicos de calibre normal. Corazón de tamaño normal, no se observa derrame pericárdico. Pequeña calcificación coronaria izquierda. No se observan linfonodos mayores de 10 mm. No se observan lesiones óseas de carácter agresivo.
Impresión diagnóstica: Sin hallazgos de significado patológico.